INFORME DE TC DE TÓRAX
ANTECEDENTES: Miocardiopatía hipertrófica en espera de miectomía septal.
HALLAZGOS: Tráquea bronquios principales permeables. Estructuras vasculares mediastínicas de trayecto y calibre normales. No se observa contacto directo de grandes vasos mediastínicos y del corazón con la pared posterior del esternón. Pequeña placa calcificada en aorta descendente proximal. Corazón de tamaño normal. Pericardio fino. Pequeña calcificación en zona de proyección del tronco de la arteria coronaria izquierda. No se identifican nódulos pulmonares sospechosos. No se observa linfonodos mediastínicos aumentados de tamaño.
IMPRESIÓN: Ateromatosis aórtica leve.